Informe de TC de tórax

Descripción de hallazgos:
Se logra adecuado contraste a nivel de la arteria pulmonar y sus ramas. Arteria pulmonar levemente aumentada de calibre, mide 30 mm a nivel del tronco principal. Ha aumentado el trombo que ocupaba la arteria basal común del lóbulo inferior derecho, Persisten defectos de llene multisegmentarios a nivel del LSI, LSD, lóbulo medio y LID, descritos en examen anterior compatibles con trombos. Se observa disminución de volumen y focos de condensación en el lóbulo inferior derecho, que no estaban presentes en control previo, Leve derrame pleural bilateral. Nódulo pulmonar de en segmento apical del LSD sin cambios. No se observa linfonodos mediastínicos aumentados de tamaño. Corazón de tamaño normal. Árbol tráqueo-bronquial principal permeable. Aorta de trayecto y calibre normal.

Impresión diagnóstica:
Persistencia de las imágenes de tromboembolismo, con aumento de tamaño de uno de ellos. Aparición de focos de condensación en el lóbulo inferior derecho. En el diagnóstico diferencial considerar neumonía vs infarto. Leve derrame pleural bilateral. Pequeño nódulo pulmonar apical derecho sin cambios.